TC de tórax

Descripción de hallazgos:
Vía aérea principal permeable. No se observa focos de condensación ni nódulos pulmonares sospechosos. No se identifica derrame pleural. Superficie pleural lisa. Grandes vasos mediastínicos de calibre conservado. Calcificaciones parietales en el arco aórtico. No se observa placas calcificadas en la aorta ascendente ni en la raíz aórtica. Corazón de tamaño conservado. Extensas calcificaciones en arterias coronarias. No se observa derrame pericárdico. Linfonodos mediastínicos de tamaño normal, algunos con tenues calcificaciones. Esqueleto torácico sin lesiones traumáticas o infiltrativas.

Impresión:
Ateromatosis aortocoronaria.